Descripción de hallazgos:
Árbol tráqueo-bronquial principal permeable. Persisten los signos de enfermedad intersticial fibrosa caracterizada por la presencia de opacidades reticulares, en vidrio esmerilado, bronquiolectasias por tracción y leve panal, de predominio basal, sin cambios significativos. No se observa derrame pleural. Nódulo pulmonar basal derecho de 7 mm sin variaciones. Corazón y grandes vasos sin cambios. Linfonodos mediastínicos, hiliares y parietales normales. Aplastamiento vertebral de T11 y L1, mayor en L1. Cálculo renal izquierdo de 5 mm como hallazgo incidental.

Impresión:
Signos de enfermedad pulmonar fibrosa asociada a colagenopatía sin cambios al comparar con estudio previo. Nódulo pulmonar basal derecho sin variaciones. Aplastamientos vertebrales T11 y L1.